TC de tórax

Descripción de hallazgos:
Tráquea y bronquios principales permeables. Fina opacidades reticulares en la periferia de ambos lóbulos inferiores asociada a leve dilatación de bronquios distales, sugerente de compromiso intersticial. No demostró focos de consolidación parenquimatosa pulmonar. Superficies pleurales normales. Corazón y vasos mediastino de calibre y trayecto conservado, calcificación severa de aorta torácica y arterias coronarias. Corazón de tamaño normal. No se demostró adenopatías mediastínicas.

Impresión diagnóstica:
Ateromatosis aortocoronaria. Compromiso pulmonar intersticial de escasa extensión en bases pulmonares, sin elementos de especificidad.